Tomografía computada de tórax

Descripción de hallazgos:
Árbol traqueobronquial principal permeable, con algunas secreciones traqueales. Tubo endotraqueal con extremo distal a 51 mm de la carina. Foco de condensación de densidad heterogénea periférico de base pleural basal anterior en el lóbulo inferior derecho. En línea atelectasia de los segmentos basales posteriores bilaterales de los lóbulos inferiores y pequeños focos de condensación peribroncovasculares asociados. Leve derrame pleural bilateral, algo mayor a derecha. No se observa neumotórax. Corazón de tamaño normal, con una relación VD/VI menor a 1. No se identifica derrame pericárdico. Defectos de llene central en las ramas arteriales pulmonares para los segmentos posterior de lóbulo superior derecho y basal anterior del lóbulo inferior derecho. Grandes vasos mediastínicos de calibre y trayecto normales. El tronco arteria pulmonar mide 25 mm. No se observan linfonodos mediastínicos ni hiliares aumentadas de tamaño. Sonda de alimentación cursando por el esófago, con el extremo distal en situación infradiafragmática. Fractura del arco posterior de la cuarta costilla izquierda, levemente conminuta, con un mínimo desplazamiento de 2 mm y fracturas conminutas del cuerpo del ambas escápulas, supraespinosa a izquierda e infraespinosa derecha. Disyunción anterior de la articulación esternoclavicular derecha, con aumento de volumen y densidad de partes blandas circundantes. Aumento difuso de tamaño la glándula tiroides.

Impresión diagnóstica:
Tromboembolismo pulmonar agudo segmentario derecho, sin signos de sobrecarga ventricular derecha. Pequeño foco de condensación periférico basal anterior derecho, que puede corresponder a un pequeño infarto - hemorragia pulmonar. Focos de condensación y atelectasia bibasales. Leve derrame pleural bilateral. Fracturas del arco posterior de la cuarta costilla izquierda y de ambas escápulas. Disyunción anterior de la articulación esternoclavicular derecha.